Informe de TC de tórax
Hallazgos: Aorta torácica de calibre normal, sin alteraciones parietales. Troncos supraaórticos de calibre y configuración normal. Leve aumento de calibre de las arterias bronquiales. Arteria pulmonar aumentada de calibre a nivel del tronco, presentando un diámetro de 3.1 cm. Vena cava superior e inferior permeables en su trayecto toracico, sin imágenes de trombos ni otras alteraciones. Corazón de tamaño global conservado, llamando la atención configuración tubular del ventrículo izquierdo y aumento de tamaño de la aurícula izquierda. Leve derrame pleural derecho, sin realce de las hojas pleurales. Tráquea y bronquios principales permeables. Parénquima pulmonar sin masas, nódulos ni áreas de condensación, tampoco observo signos de enfermedad pulmonar intersticial. Banda atelectásica en el lóbulo medio. Derrame pericárdico laminar.
Impresión: Leve derrame pleural derecho. Derrame pericárdico laminar. No observo compresión ni trombosis de vena cava superior ni inferior a nivel toracico. Configuración tubular del ventrículo izquierdo. Aumento de calibre de la arteria pulmonar, elemento que sugiere hipertensión pulmonar.